TC de tórax

Antecedentes:
HCC. Quimioterapia. Se dispone de examen previo del 10-01-2019 comparar.

Hallazgos:
Vía aérea principal permeable. No se observan condensaciones ni nódulos pulmonares mayores 5 mm de diámetro. Alteración difusa de la arquitectura pulmonar caracterizados por bronquiectasias por tracción, retículo y panalización son de similar cuantía y distribución que en examen previo. No se observa derrame pleural. Pericardio fino. Corazón de tamaño normal. Ateromatosis aorto-coronaria. Grandes vasos mediastínicos de trayecto habitual. Tronco de la arteria pulmonar de 33 mm de diámetro. No se observan linfonodos mediastínicos aumentados de tamaño. No se observan lesiones óseas traumáticas ni destructivas en el esqueleto torácico. Pequeña hernia hiatal por deslizamiento.

Impresión diagnóstica:
No se observan hallazgos de diseminación en el tórax. Enfermedad pulmonar intersticial difusa fibrosa similar que en el estudio previo. Dilatación de la arteria pulmonar que podría representar hipertensión pulmonar. Ateromatosis aórtico coronaria. Hernia hiatal por deslizamiento.